Tomografía computada de tórax
Descripción de hallazgos: Vía aérea principal permeable. Derrame pleural bilateral leve a derecha y moderado a izquierda, con densidad de agua. No se observa neumotórax. Tenues focos de vidrio esmerilado peribroncovasculares en el lóbulo medio y segmento basal medial del lóbulo inferior derecho, inespecíficos, que pueden ser de origen hipoventilatorio. Atelectasia parcial de los lóbulos inferiores, mayor a izquierda. No se identifica nódulos sospechosos. Grandes vasos del mediastino permeables y de calibre conservado. Corazón de tamaño normal. No se observa derrame pericárdico. Linfonodos mediastínicos de tamaño normal. En ventana ósea no se observa lesiones traumáticas ni destructivas.
Impresión diagnóstica: Derrame pleural bilateral mayor izquierda. Resto del examen sin hallazgos de significado patológico.